INFORME DE TC DE TÓRAX

HALLAZGOS:
Vía aérea central permeable. No se observa focos de condensación. Nódulo sólido de 3 mm del segmento superior del lóbulo inferior izquierdo (imagen 123). No se observa derrame pleural ni pericárdico. Corazón de tamaño normal. Grandes vasos mediastínicos de trayecto calibre normales. No se observa adenopatías mediastínicas, hiliares ni axilares. Tiroides impresiona de tamaño aumentado, de bordes convexos, no se identifican nódulos en su espesor. No se observa lesiones óseas traumáticas ni destructivas.

IMPRESIÓN DIAGNÓSTICA:
Pequeño nódulo pulmonar en el lóbulo inferior izquierdo, inespecífico. Bocio difuso.